Tomografía computada de tórax
Hallazgos: Árbol tráqueo-bronquial principal permeable. Engrosamiento parietal bronquial bilateral. Pulmones sin imágenes de condensación. Múltiples nódulos calcificados bilaterales de hasta 4 mm. No se observa nódulos pulmonares sospechosos. Grandes vasos mediastínicos de trayecto y calibre normal. No se observa derrame pleural. No se observa linfonodos mediastínicos aumentados de tamaño. Corazón de tamaño normal. Válvula protésica mitral. Ateromatosis de arterias coronarias. Pericardio discontinuo a derecha, posiblemente en contexto postquirúrgico. Alambres de esternotomía bien alineados. Esqueleto torácico sin lesiones destructivas. Quiste renal derecho de 24 mm. Nódulo renal derecho de 6 mm con densidad de tejido adiposo, compatible con pequeño angiomiolipoma.
Impresión: Ateromatosis coronaria. Resto sin hallazgos significativos.